Tomografía computada de tórax
Hallazgos: Adecuado contraste de arteria pulmonar y sus ramas principales. Dilatación y defectos de llene centrales compatibles con trombos en la rama pulmonar derecha, con compromiso de la rama lobar superior y de la arteria interlobar, extendiéndose a ramas segmentarias y subsegmentarias, así como de la rama para el lóbulo superior izquierdo. También se observa defectos similares en las ramas segmentarias del lóbulo inferior izquierdo con extensión distal. El tronco de la arteria pulmonar es de calibre normal. Corazón de tamaño normal, con relación VD/VI menor de 1. No se observa derrame pericárdico. Aorta torácica de calibre conservado, con calcificaciones parietales. No se observa adenopatías mediastínicas ni hiliares. Vía aérea principal permeable. Tubo endotraqueal a 25 mm de la carina. Sobredistensión del cuff del tubo. Opacidades en vidrio esmerilado parcheadas derechas, a izquierda confluentes en el lóbulo superior, asociadas a pequeños focos de condensación periféricos, así como en la língula y los segmentos superior y basal posterior del lóbulo inferior. Nódulo de 5 mm en el segmento basal lateral del lóbulo inferior izquierdo. Aumento de densidad del tejido subcutáneo de la región preesternal compatible con edema. Fracturas de los arcos costales anteriores 2º al 5º bilaterales, con desplazamiento de los segmentos óseos en el segundo arco costal derecho y cuarto izquierdo.
Impresión: Tromboembolismo pulmonar de aspecto agudo bilateral, sin signos de sobrecarga ventricular derecha. Vidrio esmerilado y focos de condensación bilaterales sugerentes de infarto - hemorragia pulmonar. Pequeño nódulo del lóbulo inferior izquierdo de naturaleza indeterminada. Fracturas costales bilaterales.